Informe de TC de tórax
Descripción de hallazgos: Tubo de traqueostomía bien posicionado. Tráquea y árbol bronquial principal permeables. Pulmones hipoinsuflados. En segmentos superior y basal posterior se observan algunas opacidades nodulares y en vidrio esmerilado y pequeños focos de relleno alveolar periféricos. Atelectasias subsegmentarias bibasales. Superficie pleural y pericárdica sin alteraciones. Corazón de tamaño normal. Grandes vasos mediastínicos de trayecto y calibre normales. No se observan linfonodos mediastínicos ni hiliares mayores de 10 mm. Catéter venoso central subclavio derecho con extremo distal en vena cava superior. No se observan lesiones óseas traumáticas ni destructivas evidentes. Sonda enteral, con extremo distal avanzada al abdomen.
Impresión: Opacidades nodulares, en vidrio esmerilado y pequeños focos de relleno alveolar en el lóbulo inferior derecho, de posible origen inflamatorio-infeccioso.